TC DE TÓRAX

DESCRIPCIÓN DE HALLAZGOS:
Examen técnicamente adecuado. El tronco de la arteria pulmonar, es de calibre conservado, mide 25 mm, no identificándose defectos de llene en su trayecto. La relación VD/VI es menor a 1. Aorta de calibre conservado. Árbol tráqueo-bronquial principal permeable. Pulmones bien insuflados, sin nódulos. Condensación de los segmentos basales bilaterales de predominio derecho, asociado a atelectasias de estos segmentos. Leve derrame pleural bilateral mayor a derecha. No se observa linfonodos mediastínicos aumentados de tamaño. Corazón de tamaño normal.

IMPRESIÓN:
Examen sin evidencias de TEP. Condensaciones bibasales asociadas a leve derrame pleural de predominio derecho.